Informe de TC de tórax

Hallazgos:
Examen técnicamente adecuado, con buena opacificación de la arteria pulmonar y sus ramas. No se observan defectos de llene endovasculares en el árbol arterial pulmonar compatibles con trombos. Tronco de la arteria pulmonar de 27 mm de diámetro. Relación VD/VI < 1. Ambos valores en rango normal. Restantes vasos mediastínicos sin alteraciones. Corazón de tamaño normal. No se observa derrame pericárdico. Linfonodos paratraqueales inferiores derechos, retrotraqueales, aortopulmonares y subcarinales aumentados de tamaño, estos últimos de hasta 16 mm en su eje menor. Árbol traqueo-bronquial principal permeable. Derrame pleural bilateral de leve cuantía, asociado a tenues opacidades pulmonares bibasales y hacia sus segmentos posteriores, en posible contexto de hipoinsuflacion secundaria. Parénquima pulmonar sin imágenes de condensación ni nódulos. Esqueleto torácico sin lesiones óseas destructivas. Vesicula biliar parcialmente distendida y solo visualizada parcialmente, impresiona con leve engrosamiento parietal.

Impresión:
Examen negativo para tromboembolismo pulmonar. Leve derrame pleural bilateral. Linfonodos mediastínicos aumentado de tamaño, de aspecto inespecífico. Aparente engrosamiento parietal de vesícula biliar. Se sugiere estudio con ecografía abdominal.